TC DE TÓRAX

HALLAZGOS:
Árbol tráqueo bronquial principal permeable. Corazón de tamaño normal. No se identifica derrame pericárdico. Aorta y ramas principales permeables, de calibre conservado. Ateromatosis cálcica de la aorta ascendente, descendente y del cayado aórtico y arterias coronales. Se identifican múltiples linfonodos mediastínicos a nivel paratraqueal, subcarinal, en la ventana aorto pulmonar, todos ellos menores de 10 mm. Se identifican múltiples opacidades reticulares asociado a bronquiectasias y bronquioloectasias por tracción. Ocupación del espacio alveolar asociado a dilatación bronquial y signos de impactación mucosa de la vía aérea a nivel del segmento posterior del lóbulo superior derecho, segmento superior y basal lateral y basal posterior del lóbulo inferior derecho. Áreas de enfisema centro acinar y paraseptal difuso bilateral. Bandas atelectásicas subsegmentarias bibasales. No observo derrame pleural ni neumotórax.

IMPRESIÓN DIAGNÓSTICA:
Hallazgo compatible con neumonia multifocal derecha. Enfisema pulmonar difuso bilateral. Lesión nodular, asociada a imágenes retráctiles en el lóbulo superior derecho, de aspecto cicatricial.